INFORME DE TC DE TÓRAX
DESCRIPCIÓN DE HALLAZGOS: Árbol tráqueo-bronquial principal permeable. Traqueostomía. Disminución del neumotórax izquierdo en comparación con examen previo, con reexpansión pulmonar. Actualmente se identifica neumotórax anterior laminar. Tubo de drenaje pleural con extremo distal en región apical medial izquierda. Mediastino bien situado. Grandes vasos mediastínicos y aorta de trayecto y calibre normal. Los focos de condensación en ambos lóbulos inferiores, han disminuido considerablemente de tamaño. Derrame pleural laminar izquierdo, de menor tamaño que estudio anterior. Ha desaparecido el derrame pleural derecho. No son evidentes las áreas de opacidad periféricas en vidrio esmerilado del LSD. Vía venosa subclavia derecha con extremo distal insinuado en aurícula derecha. Sonda enteral con extremo distal en abdomen. No se observa linfonodos mediastínicos aumentados de tamaño. Corazón de tamaño normal. Fracturas vertebrales dorsales bajas.
IMPRESIÓN: Neumotórax laminar izquierdo. Focos de condensación pulmonar bibasal, de menor tamaño que estudio anterior. Leve derrame pleural izquierdo.